Tomografía computada de tórax
Hallazgos: Estudio con artefacto de movimiento. Tráquea y bronquios principales permeables. Leve engrosamiento bronquial bilateral asociado a impactación mucosa aislada de bronquios subsegmentarios. Patrón de atenuación mosaico difuso con áreas de atrapamiento aéreo. No se observan focos de condensación en el parénquima pulmonar. Atelectasias subsegmentarias bibasales. Nódulo del segmento basal lateral del lóbulo inferior izquierdo, mide 5 mm, sin cambios (imagen 212). Nódulos poligonales en relación a atelectasia en el segmento basal lateral del lóbulo inferior izquierdo, de 4 y 5mm, sin cambios respecto a estudio previo, que impresionan corresponder a linfonodos (imagen 208). Nódulo calcificado en el segmento anterior del lóbulo superior derecho de 3mm, sin cambios respecto a estudio previo (imagen 136). No se observan nuevos nódulos pulmonares. Pleura y pericardio sin alteraciones. Corazón de tamaño normal. Esclerosis cálcica mitro-aórtica. Tenues calcificaciones en la arteria coronaria derecha y descendente anterior. Grandes vasos mediastínicos de calibre y trayecto normales. Tronco de la arteria pulmonar de 24mm. Placas calcificadas marginales del arco aórtico y tronco braquiocefálico derecho. Linfonodos mediastínicos prevascular prominente, sin cambios. No se observan lesiones óseas destructivas. Catéter venoso central subclavio izquierdo con extremo distal en vena cava superior. Hernia hiatal por deslizamiento. Estudio en ventana ósea no demuestra lesiones infiltrativas.
Impresión: Nódulos pulmonares sin cambios respecto a estudio previo. Signos de atrapamiento aéreo. Ateromatosis aorto-coronaria.